Tomografía computada de tórax
Hallazgos: Árbol traqueo-bronquial principal permeable. Pulmones adecuadamente insuflados, múltiples opacidades nodulares en ambos lóbulos superiores, de predominio a derecha, de ubicación principalmente peribronquial, asociado a opacidades de relleno alveolar periféricas en el lóbulo inferior derecho. Leve a moderado derrame pleural izquierdo sin signos de loculación y atelectasia subsegmentaria pasiva asociada. Corazón de tamaño normal. Grandes vasos mediastínicos de trayecto y calibre normales. Adenopatías paratraqueales y precarinales, que miden hasta 14 mm de diámetro mayor. Esqueleto torácico sin lesiones. Incidentalmente, se observa sólo el lóbulo tiroideo izquierdo, con un nódulo hipodenso de 12 mm, y pequeñas calcificaciones en el espesor del parénquima.
Impresión: Opacidades nodulares de ambos lóbulos superiores, con predominio a derecha, sugerentes de un compromiso inflamatorio-infeccioso pulmonar. Derrame pleural izquierdo y atelectasia pasiva del LII. Adenopatías mediastínicas. Nódulo tiroideo izquierdo.